Informe de TC de tórax
Descripción de hallazgos: Árbol traqueo-bronquial principal permeable. Persiste el compromiso reticular y vidrio esmerilado cortical asociado a dilatación bronquiolar bibasal sin cambios. Leve enfisema paraseptal. No se observan focos de condensación ni nódulos sospechosos, tampoco derrame pleural. Bandas atelectásicas en base izquierda y língula. Clips metálicos en mediastino anterior Cardiomegalia global. Calcificaciones coronarias y del plano valvular aórtico. Leve derrame pericárdico, sin cambios. Grandes vasos mediastínicos de trayecto y calibre normales. Placas ateromatosas calcificadas en aorta y vasos supraaórticos. No se observan linfonodos mediastínicos aumentados de tamaño. Marcapasos en la región pectoral derecha, con extremos de electrodos en aurícula derecha, VD. Aumento de tamaño tiroideo. Cálculo vesicular parcialmente calcificado.
Impresión: Control timoma operado, sin signos de recidiva. Signos de enfermedad pulmonar difusa con patrón indeterminado, sin variaciones significativas. Leve enfisema pulmonar paraseptal. Colecistolitiasis.